HALLAZGOS:
Examen limitado por artefacto de movimiento respiratorio y en estudio en espiración. Vía aérea central permeable. Atelectasia parcial del lóbulo inferior derecho. Nódulo pulmonar de 5 mm paracisural derecho. Derrame pleural laminar derecho y leve a izquierda. No se observa neumotórax. Grandes vasos mediastínicos de calibre conservado, con placas de ateroma calcificadas parietales aórticas y en troncos supraaórticos, los que se encuentran elongados. Corazón aumentado de tamaño, con crecimiento de las cavidades derechas. Leve cantidad de líquido pericárdico. Linfonodos mediastínicos de tamaño normal.

IMPRESIÓN:
Derrame pleural leve a izquierda y laminar derecho. Nódulo pulmonar derecho de naturaleza indeterminada. Cardiomegalia leve. Ateromatosis cálcica aórtica, de troncos supraaórticos y arterias coronarias.